TC de tórax

Descripción de hallazgos:
Masa en el núcleo del lóbulo superior derecho que obstruye el bronquio fuente derecho, compromete la carina e infiltra mediastino, comprometiendo arteria pulmonar derecha, vena pulmonar superior derecha y vena cava superior con paso filiforme de medio de contraste a través de esta última. Además se observan nódulos de bordes espiculados en segmento apical del lóbulo superior derecho el mayor de 2 cm. asociado a septos interlobulillares engrosados,. Enfisema paraseptal y centrolobulillar en lóbulos superiores. No se observa derrame pleural. Linfonodos mediastínico prevascular y subaortico de 9 mm de diámetro en el eje menor. Linfonodos mediastínicos confluentes en la región subcarinal, paratraqueal inferior bilateral, de contornos mal definidos lo que sugiere extensión extracapsular. Adenopatias hiliares derechas de hasta 17 mm de diámetro. Corazón de tamaño normal, sin derrame pericardico. Nodulo SSRR derecho hipodenso de 2 cm de diámetro. Asimetría de la región subglótica concordante con diagnóstico de referencia.

Impresión:
Masa del lóbulo superior derecho de aspecto neoplásico con compromiso de la carina e invasión mediastínica. Adenopatías mediastínicas ipsi y contralaterales. Nódulo SSRR derecho. Enfisema pulmonar.